Informe de TC de tórax
Descripción de hallazgos: Tráquea y bronquios principales permeables. Parénquima pulmonar parcialmente insuflado, sin signos de enfermedad pulmonar intersticial. No se demostró nódulos pulmonares sospechosos. Nódulo triangular en lóbulo medio con características de linfonodo típico, de 5 mm (imagen 147). No se demostró derrame pleural ni pericárdico. Corazón y vasos mediastínicos calibre y trayecto normales. No se observan linfoadenopatías hiliares ni mediastínicas. Las superficies de la pleura y pericardio son normales. En la estructura ósea del tórax no se demostró lesiones destructivas.
Impresión: Sin evidencia de diseminación torácica.